TC de tórax
Hallazgos: Artefacto de movimiento que limita el estudio. Se logra adecuado contraste a nivel de arteria pulmonar y ramas segmentarias. No se observan defectos de llene sugerentes de trombos. Arteria pulmonar a nivel de la bifurcación de calibre normal. Mide 26 mm a nivel del tronco. Cámaras cardiacas de tamaño normal, sin desviación de septo y con relación VD/VI menor a 1. Aorta de calibre normal, elongada y con placas de ateroma, algunas ulceradas. Árbol tráqueo-bronquial principal permeable. Secreciones en traquea. Pulmones hipoinsuflados, sin imágenes de condensación. No se observa derrame pleural. No se observa linfonodos mediastínicos aumentados de tamaño. Cambios degenerativo en columna dorsal.
Impresión diagnóstica: Examen sin evidencia de tromboembolismo. Ateromatosis aórtica, con algunas placas ulceradas. Cambios degenerativo en columna dorsal.